Antecedentes clínicos:
Tabaquismo.

Descripción de hallazgos:
Tráquea y bronquios permeables. Secreciones en el bronquio principal derecho. Enfisema pulmonar de predominio centrolobulillar mayor en los lóbulos superiores. No se observan focos de condensación. Nódulo de 5 mm en el lóbulo inferior derecho (imagen 85). Superficies pleurales normales, sin derrame. Aorta torácica trayecto y calibre normal. Placas de calcio en el cayado y la arteria DA. Corazón de tamaño normal. No se observan linfonodos mediastínicos o hiliares aumentados de tamaño. Glándula tiroides de estructura heterogénea. Cambios degenerativos de columna dorsal.

Impresión:
Enfisema pulmonar. Nódulo pulmonar derecho naturaleza indeterminada. Aterosclerosis aórtica y coronaria.